Hallazgos: Árbol tráqueo bronquial principal permeable. No se observa imágenes de condensación ni nódulos sospechosos. Atelectasias subsegmentarias bibasales. Superficies pleurales y pericardio sin alteraciones. No se observa derrame. Corazón de tamaño normal. Grandes vasos mediastínicos de trayecto y calibre conservado. El tronco de la arteria pulmonar mide 26 mm. Catéter reservorio en tejido celular subcutáneo supraclavicular derecho, con extremo distal en aurícula derecha. No se observa linfonodos mediastínicos, supraclaviculares ni axilares aumentados de tamaño. No se observa lesiones óseas destructivas.
Impresión: Examen sin hallazgos de significado patológico.